TOMOGRAFÍA COMPUTADA DE TÓRAX

HALLAZGOS:
Árbol tráqueo-bronquial principal permeable. No se observan imágenes de condensación ni nódulos pulmonares sospechosos. Engrosamiento pleuroparenquimatoso apical izquierdo, de aspecto secuelar. Pericardio sin alteraciones. No se observa derrame pleural. Grandes vasos mediastínicos de trayecto y calibre normales. Corazón de tamaño normal. No se identifican linfonodos mediastínicos mayores de 10 mm. Linfonodos axilares derechos de hasta 6 mm. Esqueleto torácico sin lesiones de aspecto infiltrativo ni destructiva.

IMPRESIÓN DIAGNÓSTICA:
Examen sin hallazgos patológicos significativos.